TC de tórax

Hallazgos:
Examen técnicamente adecuado, con buena opacificación de la arteria pulmonar y sus ramas. No se observan defectos de llene en el árbol arterial pulmonar compatibles con trombos. Tronco de la arteria pulmonar de 22 mm de diámetro. Relación VD/VI < 1. Ambos valores en rango normal. Grandes vasos mediastínicos sin alteraciones. Adenopatia en ventana aorto pulmonar de 10 mm. de diámetro menor. Corazón de tamaño normal. Árbol traqueo-bronquial principal permeable. Pulmones adecuadamente insuflados, sin imágenes de condensación ni nódulos. Esqueleto torácico sin lesiones. Nódulo tiroideo derecho, hipodenso de 12 mm. de diámetro mayor

Impresión:
Examen sin evidencias de tromboembolismo pulmonar. Pequeña adenopatía mediastínica aorto pulmonar. Nódulo tiroideo derecho.